TC de tórax
Hallazgos: Aorta torácica permeable y de calibre normal, sin flap de disección, hematoma intramural ni cambios inflamatorios periaórticos. Troncos supraaórticos permeables y de calibre normal. El origen de las arterias coronarias es normal. Corazón de tamaño normal, con marcado aumento de grosor de la pared del ventrículo izquierdo. No se observa derrame pericárdico, tampoco derrame pleural. Finas calcificaciones coronarias. Tronco arterial pulmonar de calibre normal, sin trombos en sus ramas principales. Leve dilatación de arterias intercostales superiores. Linfonodos mediastínicos normales. Vía aérea principal permeable. No se observa focos de condensación ni nódulos pulmonares de carácter sospechoso. Sin lesiones óseas de aspecto agresivo.